TC DE TÓRAX
HALLAZGOS: Vía aérea principal permeable. Leve ascenso del hemidiafragma izquierdo. Extensas opacidades en vidrio esmerilado pulmonares bilaterales, de predominio periférico y basal, asociadas a leve engrosamiento septal en los lóbulos inferiores. Múltiples pequeñas imágenes quísticas pulmonares bilaterales, especialmente en la periferia de los lóbulos superiores. Derrame pleural laminar bilateral. Aorta torácica de calibre conservado. Aumento de calibre de la arteria pulmonar, mide 32 mm a nivel del tronco. Corazón de tamaño conservado. Linfonodos axilares, supraclaviculares, prevasculares, paratraqueales superiores e inferiores, subcarinales, e hiliares bilaterales aumentados de tamaño hasta 22 mm.
IMPRESIÓN: Adenopatías supraclaviculares, mediastínicas e hiliares bilaterales. Los hallazgos descritos en el parénquima pulmonar pudieran estar en contexto de síndrome linfoproliferativo. Como diagnóstico diferencial, considerar infección por P. jirovecii. Derrame pleural laminar bilateral. Aumento de calibre de la arteria pulmonar, hallazgo que puede traducir cierto grado de hipertensión pulmonar.